TC de tórax

Hallazgos:
Colección mediastínica anterior, ya visualizada en examen previo, que impresiona de menor tamaño con respecto a examen previo. Actualmente presenta menor componente líquido, con gas en su interior. Mide aproximadamente 15 x 3.1 x 2.2 cm en su componente anterior, extendiéndose hacia cefálico hacia el espacio cervical anterior. El componente paraaórtico derecho mide 49 x 15 mm medidos en el eje axial e impresiona de menor tamaño. Foco cavitado de 15 x 21 mm en segmento anterior del lóbulo superior derecho. Múltiples nódulos sólidos de parénquima pulmonar y en pleura, de diferente tamaño y distribución al azar, ya visualizados en exámenes anteriores, compatibles con diseminación secundaria de enfermedad de base, la mayoría de mayor tamaño. Corazón y grandes vasos mediastínicos sin cambios. No se observan linfonodos mayores a 10 mm. Leve cantidad de derrame pleural bilateral.

Impresión:
Colección mediastínica anterior, según lo descrito, que impresiona de menor cuantía que en examen previo. Cavitación pulmonar derecha Múltiples nódulos sólidos bilaterales, compatibles con enfermedad metastásica de neoplasia conocida, que impresionan de mayor tamaño.